Hallazgos:
Secreciones en la tráquea. Bandas atelectásicas bilaterales. No se observan focos de condensación. Superficies pleurales normales. La aorta ascendente mide 31 mm y la descendente 25 mm. El tronco de la arteria pulmonar principal mide 24 mm. Corazón de tamaño normal. Linfonodos mediastínicos menores de 10 mm. Adenopatías axilares bilaterales, la mayor de ellas ubicada en la axila derecha de 16 mm.

Impresión diagnóstica:
Bandas atelectásicas bilaterales. Adenopatías axilares.